Hallazgos:
La pequeña opacidad nodular del lóbulo superior derecho no presenta variaciones. No han aparecido nódulos pulmonares. Superficies pleurales normales. Grandes vasos de configuración y calibre normal. Corazón de tamaño conservado. No se observa aparición de adenopatías hiliares ni mediastínicas.

Impresión diagnóstica:
Examen sin cambios al comparar con estudios previos.